Descripción de hallazgos:
Traquea y bronquios principales permeables. Pulmones poco insuflados. Con fenómenos hipoventilatorios, no se demostró nódulos o masas pulmonares sospechosas. Superficies pleurales normales, sin derrame pleural. Pericardio fino, sin calcificaciones o derrame. Escasas imágenes de impactación mucosa bronquial. Hay calcificación moderada del arco aórtica, con marcada tortuosidad de los troncos supraaórticos. Calcificación de arterias coronarias. Tronco de la arteria pulmonar de calibre normal. No se demostró lesiones óseas sospechosas.

Impresión diagnóstica:
Sin evidencia de diseminación torácica de su enfermedad de base. Ateromatosis aortocoronaria.